Hallazgos: Arbol traqueo bronquial principal permeable. Tenues opacidades en vidrio esmerilado de distribución parchada bilateral, las que se asocian a algunas opacidades reticulares intralobulillares, periféricas bilaterales. Nódulo de 4 mm en el segmento anterior del LSD. Corazón de tamaño normal. No se observa derrame pericárdico. Dilatación de la arteria pulmonar hasta 35 mm. Aorta toracica de calibre conservado. Ganglios mediastinicos de tamaño en limites normales. Esqueleto torácico sin lesiones óseas destructivas.
Impresión: Nódulo pulmonar de aspecto indeterminado. Signos de hipertensión pulmonar, la alteración de la densidad del parénquima pulmonar con patrón predominante en vidrio esmerilado pudiera estar en este mismo contexto.